Informe de TC de tórax

Hallazgos:
Árbol traqueo-bronquial principal permeable. Persiste de compromiso alveolar bilateral, de distribución peribroncovascular, con leve disminución de los focos de relleno alveolar en el lóbulo medio, lóbulo superior e inferior derecho y aumento de las opacidades en vidrio esmerilado en ubicaciones descritas. Leve derrame pleural bilateral, de similar cuantía. Atelectasias pasivas bilaterales. No se observa derrame pericárdico. Corazón de tamaño normal. Ateromatosis cálcica de arterias coronarias. Grandes vasos mediastínicos de trayecto y calibre normal. Persiste el compromiso adenopático a nivel cervical inferior y mediastínico, sin cambios significativos respecto estudio previo. No se observan adenopatías hiliares. Catéter venoso yugular derecho con extremo distal en vena cava superior. Resto del examen sin variación.

Impresión:
Disminución de los focos de relleno alveolar y leve aumento de opacidades en vidrio esmerilado en ubicaciones descritas. Leve derrame pleural bilateral, de similar cuantía. Resto del examen sin cambios significativos.